TC de tórax

Descripción de hallazgos:
Vía aérea principal permeable. No se observan imágenes de condensación. Persisten nódulos pulmonares bilaterales, el mayor de 10 mm en el segmento basal posterior del lóbulo inferior izquierdo. Aumento de tamaño de algunos nódulos, a modo de ejemplo un nódulo del segmento anterior del lóbulo inferior izquierdo que previamente medía 2 mm, actualmente mide 4 mm, otro del segmento superior del lóbulo inferior derecho que media 6 mm actualmente mide 12 y produce pequeño broncocele a distal. Pequeños nódulos pulmonares calcificados bilaterales, posiblemente granulomas. No se observa derrame pleural. Grandes vasos mediastínicos de calibre conservado, con placas de ateroma parietales aórticas parcialmente calcificadas. Corazón levemente aumentado de tamaño, con crecimiento de la aurícula izquierda. Linfonodos mediastínicos de tamaño normal. Calcificaciones en arterias coronarias. Nódulos tiroideos bilaterales parcialmente calcificados, sin calcificaciones. Pequeña hernia diafragmática posterior derecha con contenido adiposo. Imagen nodular densa de aproximadamente 4 mm adyacente a la pleura en la región basal izquierda.

Impresión:
Nódulos pulmonares bilaterales compatibles con metástasis, con leve aumento de tamaño de algunos Ateromatosis cálcica aórtica y de arterias coronarias. Cardiomegalia leve con crecimiento de aurícula izquierda. Nódulos tiroideos. /addendum 12-Nov-13 Addendum creado por [NOMBRE] Addendum: En antecedentes clínicos dice: agosto del 2011. Debe decir: agosto del 2013.